TC de tórax

Hallazgos:
Adecuado contraste de la arteria pulmonar, que mide 31 mm. de diámetro a nivel de la bifurcación. Defectos de llene a nivel de las ramas de los segmentos basales a derecha. Corazón de tamaño normal. Relación VD:VI menor a 1.No se observa derrame pericardio. Aorta toracica de trayecto y calibre habitual. Traquea y bronquios principales permeables. Inadecuada insuflación pulmonar, con finas atelectasias en la base pulmonar derecha y artefactos de movimiento que limitan la evaluacion del examen. No se observa derrame pleural ni neumotórax.

Impresión:
Tromboembolismo pulmonar de ramas segmentarias basales a derecha, con evidencias de hipertensión pulmonar, sin signos de sobrecarga ventricular derecha.